Hallazgos:
Árbol traqueobronquial principal permeable. Engrosamiento bronquial bilateral. No se observa foco de condensación ni nódulos sospechosos. Resolución casi total de las opacidades en vidrio esmerilado bilaterales. Persisten las opacidades reticulares periféricas bilaterales con bronquiolectasias por tracción. No ha aparecido panalización. Enfisema centrolobulillar y paraseptal, sin cambios. No se observa derrame pleural. Corazón de tamaño normal. Pericardio sin alteraciones. Ateromatosis coronaria y calcificación del anillo mitral. El tronco de la arteria pulmonar mide 33 mm. Resto de los grandes vasos mediastínicos de trayecto y calibre conservados. Placas de ateroma calcificadas en aorta descendente, arco aórtico y aorta descendente. No se observan adenopatías mediastínicas ni axilares. En el esqueleto torácico no se observan lesiones óseas destructivas. Cambios degenerativos dorsolumbares. Fracturas antiguas del arco posterior de la sexta y séptima costillas izquierdas. Dilatación del esófago distal.

Impresión diagnóstica:
Enfisema y enfermedad pulmonar intersticial fibrosante con patrón indeterminado para UIP, con resolución del vidrio esmerilado. Signos de hipertensión pulmonar. Ateromatosis aórtica y coronaria. Dilatación esofágica.